TOMOGRAFÍA COMPUTADA DE TÓRAX
HALLAZGOS: Tráquea y bronquios principales permeables, de calibre normal. Múltiples focos de vidrio esmerilado y áreas de condensación de predominio periférico y ubicados en todos los lóbulos, de mayor tamaño en segmentos medios y superiores. No se observa derrame pleural ni neumotórax. No se observa linfonodos mediastínicos mayores de 10 mm. Corazón de tamaño normal. Sin derrame pericárdico. Grandes vasos mediastínicos de trayecto y calibre normal. Ateromatosis calcificada en aorta, vasos supraaórticos y coronarios. Esqueleto torácico sin lesiones agresivas. Espondilosis multisegmentaria con hipercifosis y acuñamiento de cuerpos vertebrales T6 a T9, T12 y L1. Hernia hiatal, con fondo gástrico ascendido al tórax. Tiroides aumentada de tamaño, con nódulos bilaterales. Divertículos en segmentos visibles del colon, sin signos de complicación.
IMPRESIÓN: Hallazgos descritos son altamente sugerentes de neumonía por Covid 19. Ateromatosis aortocoronaria y de vasos supraaórticos. Acuñamientos vertebrales dorsales y lumbar superior. Hernia hiatal. Bocio nodular.